TC de tórax
Hallazgos: Árbol traqueobronquial principal permeable. No se observan focos de condensación ni nódulos pulmonares sospechosos. Discreto retículo subpleural hacia el aspecto lateral del lóbulo medio y en lóbulos inferiores, que sigue en parte el recorrido de las cisuras mayores en su contacto con la periferia. También se aprecia mínimo retículo hacia el aspecto posterior de los lóbulos inferiores. Estos cambios no muestran un claro gradiente cefalocaudal ni asocian la presencia de bronquiectasias o panalización. No identifico nódulos pulmonares sospechosos ni focos de condensación. Corazón de tamaño normal. Superficies pleurales y pericardio sin alteraciones. Grandes vasos mediastínicos de calibre y trayecto conservados. Linfonodos mediastínicos menores de 10 mm. Esqueleto torácico sin lesiones agresivas. Retículo y vidrio esmerilado en el aspecto medial del lóbulo inferior derecho, adyacente a los cambios degenerativos osteofíticos de la columna dorsal , como hallazgo sin traducción patológica.
Impresión diagnóstica: Signos de enfermedad pulmonar difusa incipiente, de extensión limitada y sin caracteres de especificidad.